Informe de TC de tórax
Antecedentes: Paciente en estudio por adenopatías cervicales, solicito descartar compromiso linfoproliferativo difuso.
Hallazgos: Vía aérea central principal permeable. No identifico focos de condensación ni nódulos pulmonares sospechosos. Bandas atelectásicas basales, algo mayores en lóbulos inferiores y língula. Corazón de tamaño normal. Calcificaciones en vasos coronarios. Superficies pleurales sin alteraciones. Pericardio fino, sin derrame. Grandes vasos mediastínicos de calibre normal. Leve ateromatosis en el arco y aorta descendente. Linfonodos mediastínicos, hiliares y axilares menores de 10 mm. Dos linfonodos adyacentes a la carótida común y yugular izquierda de 9 y 6 mm en sus ejes axiales mayores. Esqueleto torácico sin lesiones agresivas evidentes.
Impresión: Ateromatosis aórtica y coronaria. Linfonodos cervicales anteriores izquierdos en grupo III.